Hallazgos: Tráquea y bronquios principales permeables. No se identifican imágenes de condensación. Finas opacidades subpleurales que se resuelve en prono. Leve enfisema pulmonar paraseptal y centroacinar . No se identifican nódulos pulmonares sospechosos. Aorta torácica de calibre normal, con moderado ateroma del arco. Arteria pulmonar de calibre conservado. No hay adenopatías hiliares ni mediastínicas. Silueta cardíaca de tamaño normal. No hay derrame pleural ni neumotórax, tampoco derrame pericárdico.
Impresión diagnóstica: Ateromatosis de la aorta torácica. Leve enfisema pulmonar.